Informe de TC de tórax

Antecedentes clínicos de Ca de mama izquierdo en control. Se dispone tomografía computada del 29 de marzo del 2018 para comparar. Hallazgos. Tráquea y bronquios de calibre normal, permeables. Incremento de tamaño de los nódulos pulmonares bilaterales de distribución aleatoria, el mayor con diámetro de 12 mm, siendo previamente de 9 mm. Nódulo en vidrio esmerilado de 12 mm en segmento posterior del lóbulo superior derecho sin variación de tamaño. Cambios actínicos en el lóbulo superior izquierdo. No se ha agregado derrame pleural. Aumento de calibre de la arteria pulmonar de 32mm, sin variación de tamaño. Aorta de calibre y trayecto normal con ateromatosis cálcica en la pared. Nódulo tiroideo derecho parcialmente calcificado sin variación. No se han agregado adenopatías en mediastino. Corazón con aumento de tamaño de la aurícula izquierda. Cambios postquirúrgicos mastectomía izquierda y axilares ipsilateral. No se han agregado lesiones óseas. Cambios degenerativos de la columna dorsal. Lesiones escleroticas del 3º y 6º arco costales izquierdas, sin variación. También hay algunas lesiones escleróticas en cuerpos vertebrales lumbares. Lesiones hepáticas no caracterizables en el presente estudio. Leve dilatación de la vía biliar extrahepática.

Impresión:
Incremento de tamaño de los nódulos pulmonares bilaterales. Nódulo subsólido persistente en lóbulo superior derecho, estable en tamaño. Lesiones escleróticas costales izquierdas y vertebrales lumbares. Nódulo tiroideo derecho, sin variación de tamaño. Ateromatosis aórtica.